INFORME DE TC DE TÓRAX
HALLAZGOS: Árbol tráqueo-bronquial principal permeable. Grandes vasos mediastínicos de trayecto y calibre normal. Pulmones bien insuflados, sin sombras de condensación. Se comparan los nódulos de los siguientes segmentos: · Anterior del LSD: 3 mm (3 mm). · Lateral del LID: 3 mm (3 mm) · Lateral del LII: 4 mm (4 mm) · Apicoposterior del LSI: 4 mm (4 mm). No se observa derrame pleural. No se observa linfonodos mediastínicos aumentados de tamaño. Corazón de tamaño normal. Catéter venoso en vena cava superior
IMPRESIÓN: Nódulos pulmonares bilaterales estables.